INFORME DE TC DE TÓRAX

DESCRIPCIÓN DE HALLAZGOS:
Árbol traqueobronquial principal permeable. Pulmones adecuadamente insuflados, presentando tenues opacidades centrolobulillares en lóbulos superiores, consistente con bronquiolitis respiratoria. No observo nódulos pulmonares mayores de 6 mm. Superficies pleurales, pericardio sin alteraciones. Hernia hiatal por deslizamiento. Corazón y vasos de mediastino de calibre y configuración normal, calcificación leve de la aorta torácica y arterias coronarias. No observo linfoadenopatías hiliares ni mediastínicas. Superficies pleurales, pericardio sin alteraciones.

IMPRESIÓN DIAGNÓSTICA:
Bronquiolitis respiratoria, entidad vinculada al hábito tabáquico. Leve ateromatosis cálcica aortocoronaria.